TC de tórax
Hallazgos: Tronco de arteria pulmonar de calibre normal, ramas principales, e intrapulmonares permeables, no se demostró evidencia de tromboembolismo. Corazón de tamaño global conservado, no hay dilatación del VD. Calcificación ateromatosa de arteria coronaria DA, calcificación leve del arco aórtico. No se aprecian adenopatías mediastínicas. Derrame pleural de leve cuantía bilateral. Tráqueocele de contenido aéreo hacia posterior, no complicado. Parénquima pulmonar poco insuflados, enfisema leve centrolobulillar y paraseptal, atelectasias subsegmentarias de predominio lóbulos inferiores, no se aprecian condensación ni opacidades significativas en vidrio esmerilado. Secuelas de fracturas costales a derecha.
Impresión: Examen negativo para tromboembolismo pulmonar. Leve derrame pleural bilateral, atelectasias basales, no se demostró foco neumónico actual. Ateromatosis coronaria. Leve enfisema.